Informe de TC de tórax

Hallazgos:
Árbol traqueo bronquial principal permeable. Engrosamiento de las paredes bronquiales. Opacidades reticulares bilaterales de distribución periférica, asociadas a bronquiolectasias por tracción, con gradiente craneocaudal y presencia de algunas áreas de panal basal derecho. No se observa imágenes de condensación ni nódulos sospechosos. No se observa derrame pleural. Corazón de tamaño normal, pericardio sin alteraciones. Grandes vasos mediastínicos de calibre y trayecto normales. Linfonodos subcarinales e hiliares derechas de hasta 13 mm. No se observa lesiones traumáticas ni infiltrativas evidentes.

Impresión:
Enfermedad pulmonar intersticial fibrótica con patrón de UIP. Adenopatías mediastínicas e hiliares derechas.